INFORME DE TC DE TÓRAX
DESCRIPCIÓN DE HALLAZGOS: Árbol traqueo-bronquial principal permeable. No se observa imágenes de condensación. Opacidad nodular subpleural de 3 mm en el segmento lingular inferior (imagen 219, serie 4). Superficie pericárdica sin alteraciones. Corazón de tamaño normal. Grandes vasos mediastínicos de calibre y trayecto normales. No se observa linfonodos mediastínicos aumentados de tamaño. Esqueleto torácico sin lesiones destructivas ni infiltrativas. Espondilosis dorsal.
IMPRESIÓN: Pequeña opacidad nodular subpleural izquierda, inespecífica.